Informe de TC de tórax

Descripción de hallazgos:
Examen técnicamente adecuado, con buena opacificación de la arteria pulmonar y sus ramas. No se observa defectos de lleno sugerentes de trombos. Tronco de la arteria pulmonar mide 19 mm. Aorta torácica de calibre normal. Cámaras cardíacas de tamaño normal, con relación ventricular conservada. Pericardio fino. Adenopatía paratraqueal inferior derecha de 10 mm, subcarinales de hasta 14 mm e hiliares bilaterales de hasta 10 mm. Superficies pleurales sin alteraciones. Vía aérea principal permeable. No se observan focos de condensación ni nódulos sospechosos. Bandas atelectásicas en lóbulo medio, língula y lóbulo inferior izquierdo. No se observa lesiones óseas de aspecto agresivo.

Impresión:
Sin evidencia de tromboembolismo pulmonar. Adenopatías mediastínicas e hiliares bilaterales, de naturaleza indeterminada.